Tomografía computada de tórax
Hallazgos: Vía aérea principal permeable. No se observa imágenes de condensación. Nódulo pulmonar de 4 mm en el segmento apical del lóbulo superior derecho. Nódulo de 2 y 4 mm subpleurales en los segmentos apicoposterior del lóbulo superior y basal lateral del lóbulo inferior a izquierda, respectivamente. No se observa derrame pleural. Grandes vasos mediastínicos de calibre conservado, con placas de ateromas parietales parcialmente calcificadas aórticas y en troncos supraaórticos, de superficie irregular especialmente en el arco aórtico. Corazón de tamaño normal. Linfonodos mediastínicos de tamaño normal. Pequeños nódulos tiroideos hipodensos.
Impresión: Nódulos pulmonares bilaterales de naturaleza indeterminada. Ateromatosis cálcica aórtica y de troncos supraaórticos, con placas aórticas de aspecto vulnerable.